Informe de TC de tórax

Descripción de hallazgos:
Árbol traqueo-bronquial principal permeable. Engrosamiento difuso de las paredes bronquiales. Nódulo pulmonar de contornos bien definidos, con calcificación central, ubicado en segmento apicoposterior de lóbulo superior izquierdo, que mide 9 mm; otro nódulo calcificado de 3 mm en el mismo segmento, ambos benignos. Pequeño nódulo de 3 mm en el segmento basal lateral del lóbulo inferior izquierdo (imagen 248). Pequeño nódulo subpleural en el segmento apical de lóbulo superior derecho de 5 mm (imagen 108). Moderado enfisema centrolobulillar y paraseptal, de predominio en lóbulos superiores. No se observa imágenes de condensación. Opacidades lineales irregulares con leve retracción pleural, de aspecto residual en la base del lóbulo inferior derecho. No se observa derrame pleural. Corazón de tamaño normal. Ateromatosis calcificada de arterias coronarias. Grandes vasos mediastínicos de trayecto y calibre normales. No se observa linfonodos mediastínicos aumentados de tamaño. Esqueleto torácico sin lesiones traumáticas ni infiltrativas evidentes. Hernia hiatal por deslizamiento. Imagen hiperdensa de 6 mm en el plano muscular adyacente a la clavícula izquierda, inespecífica. Leve dilatación de vía biliar intrahepática central y extrahepática hasta 10 mm. Pequeña hernia de la línea media supraumbilical con contenido adiposo.

Impresión:
Moderado enfisema pulmonar. Ateromatosis de arterias coronarias. Hernia hiatal.